Hallazgos: Vía aérea central permeable. Secreciones en tráquea. Traqueocele de 8 mm, no complicado. Atelectasias subsegmentarias en segmentos basales bilaterales. Tenues opacidades nodulares centrolobulillares en la periferia de los segmentos apical del lóbulo superior derecho y lateral del lóbulo medio. No se observan focos de condensación. Leve derrame pleural izquierdo. Corazón de tamaño normal. No se observa derrame pericárdico. Origen común del tronco braquiocefálico derecho y de la AC común izquierda, como variante. Grandes vasos mediastínicos de calibre normal. Placas de ateroma cálcicas en arco aórtico y troncos supraaórticos. Adenopatía retrocrural derecha de 11 mm. Linfonodo hiliar derecho de 8 mm. Tiroides de tamaño normal, con pequeño nódulo hipodenso derecho de 5 mm. Múltiples Lesiones óseas líticas de aspecto secundario en cuerpos vertebrales torácicos y cervicales bajos, algunas con compromiso de elementos posteriores. Fracturas de los cuerpos vertebrales de T4, T8 y T11, con compromiso de plataformas superiores asociado a lesiones líticas de aspecto secundario. Fractura en hueso patológico de aspecto posterior del sexto arco costal izquierdo, con componente de partes blandas y que se extiende hacia el espacio graso extrapleural.
Impresión: Signos de bronquiolitis infecciosa del lóbulo superior derecho y medio. Múltiples metástasis óseas, con fracturas en hueso patológico de cuerpos vertebrales torácicos y del sexto arco costal izquierdo, esta última con componente de partes blandas. Leve derrame pleural izquierdo. Adenopatía retrocrural derecha, posiblemente secundaria. Ateromatosis aórtica y de troncos supraaórticos. Nódulo tiroideo derecho.